Tomografía computada de tórax
Hallazgos: Vía aérea principal permeable. Derrame pleural izquierdo moderado, con densidad de agua, sin signos de loculación, que determina atelectasia completa del lóbulo inferior izquierdo. Derrame pleural derecho leve, asociado atelectasia parcial de los segmentos basales del lóbulo inferior ipsilateral. No se observa focos de condensación ni nódulos de carácter sospechoso. Grandes vasos mediastínicos permeables y de calibre conservado. Calcificaciones parietales aórticas. Várices periesofágicas. Corazón con dilatación de la cavidad derechas. También hay dilatación de la vena cava inferior. No se observa derrame pericárdico. Calcificaciones en arterias coronarias. Linfonodos cervicales inferiores izquierdos levemente aumentados de tamaño hasta 14 mm. No se observa adenopatías mediastínicas. Secuelas de fractura del cuarto arco al 7º arco costales anteriores izquierdos.
Impresión: Derrame pleural izquierdo moderado y derecho leve. Atelectasia lobar inferior izquierda. Dilatación de cámaras cardíacas derechas. Ateromatosis coronaria y aórtica. Várices periesofágicas. Pequeñas adenopatías cervicales inferiores izquierdas.